TC de tórax
Hallazgos: Arbol traqueobronquial principal permeable. Bronquiectasias cilíndricas y quísticas multisegmentarias, de predominio en lóbulo superior izquierdo, de mayor extensión en estudio previo, con engrosamiento parietal, impactación mucosa leve y opacidades en árbol en brote de predominio basal posterior derecho. Opacidades en vidrio esmerilado con patrón en mosaico. Foco de condensación basal posterior derecho. Imagen quística aérea en segmento apicoposterior izquierdo. Nódulo calcificado en el segmento ápico-posterior del lóbulo superior izquierdo, sin cambios. No se observa derrame pleural ni pericárdico. Arteria pulmonar de 31 mm de diámetro. Corazón de tamaño normal. Adenopatías hiliar derecha, subcarinal y pretraqueal inferior derecha de hasta 13 mm en su eje corto.
Impresión diagnóstica: Bronquiectasias en mayor extensión que estudio previo, asociado a signos de enfermedad de la vía aérea pequeña. Foco de condensación basal posterior derecho. Imagen quística aérea ápico posterior izquierda. Adenopatías mediastínicas de aspecto reactivo.